TC de tórax
Hallazgos: Árbol traqueo-bronquial principal permeable. Bronquiectasias cilíndricas basales bilaterales. No se observa foco de condensación. Nódulos de 3 mm paracisural menor derecha (Imagen 129), y paracisural mayor izquierda (Imagen 181), de carácter inespecífico. Superficies pleurales y pericardio sin alteraciones. Corazón de tamaño normal. Grandes vasos mediastínicos de trayecto y calibre normales. No se observan linfonodos mediastínicos aumentados de tamaño. Fractura de la octava, novena y décima costilla izquierda con signos de reparación en evolución.
Impresión diagnóstica: Nódulos pulmonares paracisurales, que pueden corresponder a linfonodos intrapulmonares. Bronquiectasias cilíndricas basales. Fracturas costales izquierdas.